Hallazgos:
Vía aérea principal permeable. No se observa focos de condensación ni nódulos mayores de 4 mm. No se observa derrame pleural. Grandes vasos mediastínicos de calibre y trayecto conservados. Catéter de reservorio en pared torácica anterior izquierda, con extremo en vena cava superior. Corazón de tamaño conservado. Linfonodos mediastínicos de tamaño normal.

Impresión:
Examen sin evidencias de diseminación macroscópica intratorácica.